TC de tórax

Hallazgos:
Examen técnicamente adecuado, con buena opacificación de la arteria pulmonar y sus ramas. No se observan defectos de llene en el árbol arterial pulmonar compatibles con trombos. Tronco de la arteria pulmonar dilatado, mide 36 mm de diámetro, similar a estudio previo. Corazón aumentado de tamaño globalmente, con leve aumento de las cavidades derechas. Dispositivo tipo Amplatzer en orejuela izquierda. No se observa derrame pericárdico. Grandes vasos mediastínicos de trayecto conservado. La aorta ascendente mide 43 mm de diámetro, similar a estudio previo. No se observan linfonodos mediastínicos, hiliares ni axilares aumentados de tamaño. Leve derrame pleural bilateral, mayor a izquierda. Árbol traqueo-bronquial principal permeable. Pulmones hipoinsuflados, con artefactos de movimientos, sin nódulos sospechosos evidentes. Opacidad en vidrio esmerilado rodeada por una condensación periférica, ubicada en el segmento lateral del lóbulo medio, de mayor densidad que la visualizada en TC abdominal del 22/07/2020. Opacidades en vidrio esmerilado de los segmentos basales posteriores y laterales de ambos lóbulos inferiores. Esqueleto torácico sin lesiones traumáticas ni infiltrativas evidentes. En segmentos visibles del abdomen se identifica daño hepático crónico y líquido libre perihepático y periesplénico.

Impresión diagnóstica:
Examen sin evidencias de tromboembolismo pulmonar. Foco de condensación del lóbulo medio, visible en estudio abdominal previo, de probable origen inflamatorio-infeccioso. Leve derrame pleural bilateral, mayor a izquierda. Signos de hipertensión pulmonar, sin cambios. Dilatación de la aorta ascendente, sin cambios.